Hallazgos: Árbol traqueo-bronquial principal permeable. Bronquiectasias cilíndricas aisladas en el lóbulo inferior izquierdo, sin cambios significativos. No se observa imágenes de condensación ni nódulos sospechosos. Nódulos pulmonares calcificados de 3 mm bilaterales, benignos. Superficies pleurales y pericardio sin alteraciones. Corazón de tamaño normal. Grandes vasos mediastínicos de trayecto y calibre normales. No se observa linfonodos mediastínicos aumentados de tamaño. Esqueleto torácico sin lesiones traumáticas ni destructivas. Focos de esclerosis esternales, inespecíficos, sin cambios desde 2010.
Impresión: Examen sin hallazgos de diseminación de primario conocido. Bronquiectasias aisladas en LII.